Descripción de hallazgos:
Vía aérea principal permeable. Múltiples de vidrio esmerilado parcheados en todos los lóbulos pulmonares, de predominio basales, periféricos y posteriores. Destaca foco de condensación con un componente posterior de aspecto nodular en el segmento superior del lóbulo inferior izquierdo, de bordes espiculados que retrae la cisura oblicua y la pleura, amputando algunos bronquios subsegmentarios. Algunas bandas atelectásicas subsegmentarias en ambas bases pulmonares. No se identifica derrame pleural ni neumotórax. Corazón de tamaño normal. No se identifica derrame pericárdico. Grandes vasos mediastínicos de trayecto y calibre normales. No se observan linfonodos mediastínicos calibre de 10 mm. No se identifica lesiones óseas traumáticas ni destructivas. No se identifican lesiones óseas traumáticas ni destructivas en el esqueleto torácico. Hígado con prominencia del lóbulo caudado y cisuras amplias. Bazo levemente aumentada tamaño, mide 126 mm. Quiste renal de aspecto simple a derecha de 52 mm

Impresión diagnóstica:
Múltiples focos de esmerilado en todos los lóbulos pulmonares, sugerentes de neumonía por COVID-19. Foco de condensación en lóbulo inferior izquierdo con componente posterior de aspecto nodular, no es posible descartar etiología neoplásica. Indispensable controlar. Signos de daño hepático crónico.